Tomografía computada de tórax

Hallazgos:
En la séptima costilla derecha persiste la extensa lesión lítica expansiva, con densidad de partes blandas asociadas en la región lateral, sin cambios significativos al comparar con estudio anterior. Esta lesión no ha aumentado de tamaño. Los planos adiposos y musculares de la pared costal se observan conservados. El área de fibrosis focal del lóbulo inferior se ha extendido, cubriendo la región del parénquima pulmonar que contacta con esta lesión. En el resto del parénquima pulmonar no se observan nódulos ni focos de condensación. En el mediastino los grandes vasos presentan configuración y calibre normal. Corazón de tamaño conservado. No se observan linfonodos mediastínicos aumentados de tamaño. No se observan alteraciones en el resto de la estructura ósea.

Impresión:
Control plasmocitoma de pared costal, sin variaciones significativas. Fibrosis focal del parénquima pulmonar adyacente y del lóbulo inferior derecho.